TC de tórax
Descripción de hallazgos: Tráquea y bronquios principales permeables. Nódulo calcificado de 3 mm en el segmento apical del lóbulo superior derecho. No se observa nódulos pulmonares no calcificados. No se observa linfonodos mediastínicos aumentados de tamaño. Grandes vasos mediastínicos sin alteraciones, salvo algunas placas calcificadas en las paredes del arco aórtico.. Corazon sin alteraciones, salvo un discreto aumento de tamaño de la aurícula izquierda. Acentuados cambios degenerativos en la columna dorsal con prominentes osteofitos.
Impresión diagnóstica: Examen sin evidencias de extensión intratorácica en su enfermedad de base.